Informe de TC de tórax
Hallazgos: Descartar tromboembolismo pulmonar, EPOC, tabaquismo suspendido, TBC tratada en la infancia. Hallazgos. Adecuado contraste de la arteria pulmonar y sus ramas. No se observa defectos de llene sugerentes de trombos. El tronco arteria pulmonar mide 29 mm, de calibre normal, sin embargo, las ramas lobares y segmentarias están dilatadas y tortuosas y sufren amputación brusca hacia la periferia. Corazón de tamaño normal, con aumento de grosor de la pared del VI. No se observa derrame pericárdico. Extensas calcificaciones en arterias coronarias. Dilatación de la aorta ascendente, mide 46 mm. Placas de ateroma calcificadas y no calcificadas en aorta y troncos supraaórticos. No se observa derrame pleural. Hernia diafragmática posterior derecha, con contenido adiposo y ascenso de la porción superior del riñón ipsilateral. No se identificaron adenopatías. Vía aérea principal permeable. Engrosamiento difuso las paredes bronquiales, con impactaciones mucosas de los bronquios distales. Atelectasia cicatricial de gran parte del lóbulo superior derecho. Nódulos calcificados bilaterales, benignos. Enfisema pulmonar paraseptal sustancial y centrolobulillar confluente. Nodulillos pulmonares bilaterales periféricos centrolobulillares en vidrio esmerilado, en el lóbulo inferior izquierdo confluentes, con pequeños focos de relleno alveolar periféricos asociados. Opacidad focal en vidrio esmerilado de 17 mm en el segmento basal anterior del lóbulo inferior derecho peribroncovascular (imagen 187). Sin lesiones óseas de carácter agresivo. Focos escleróticos en el cuerpo vertebral T12 y en arco costal derecho, con aspecto de focos de enostosis. Alambres esternotomía continuos. Clips de revascularización miocárdica. Finos electrodos epicárdicos.
Impresión diagnóstica: Sin evidencias de tromboembolismo pulmonar. Signos inflamatorios bronquiales bilaterales y de bronquiolitis infecciosa en el lóbulo inferior izquierdo. Extenso enfisema pulmonar. Algunos signos tomográficos de hipertensión pulmonar. Opacidad pulmonar focal en vidrio esmerilado en lóbulo inferior derecho, de naturaleza indeterminada, indispensable controlar. Dilatación de aorta ascendente. Ateromatosis aortocoronaria. Hipertrofia ventricular izquierda.